TC de tórax

Descripción de hallazgos:
Traquea y bronquios principales permeables, de calibre conservado, sin defectos endoluminales ni salientes de perfil. Campos pulmonares bien insuflados. No se observa condensación pulmonar ni derrame pleural. No se observa neumotórax. Cavidades cardiacas de tamaño normales Se observa derrame pericárdico. Grandes vasos del tórax de calibre conservado No se observan adenopatías hiliares ni mediastínicas. En ventana osea se observa fractura del arco anterior de la 5ta y 6ta costilla derechas, no desplazadas.

Impresión:
Fractura del arco anterior de las costillas 5ta y 6ta no desplazadas